Tomografía computada de tórax
Descripción de hallazgos: Árbol tráqueo-bronquial principal permeable. No se observan focos de condensación ni nódulos sospechosos. No se observa engrosamiento ni derrame pleural. Corazón de tamaño normal. No se observa engrosamiento ni derrame pericárdico. Grandes vasos mediastínicos de trayecto y calibre normales. Catéter de quimioterapia con su extremo en vena cava superior. No se observan linfonodos mediastínicos ni hiliares aumentados de tamaño. Linfonodo axilar izquierdo calcificado. Esqueleto torácico sin lesiones óseas traumáticas ni destructivas de carácter agresivo. En el cuerpo vertebral de T11 se observa una lesión que respeta el trabeculado óseo de carácter no agresivo, sugerente de hemangioma.
Impresión: Examen sin evidencia de diseminación torácica.